Descripción de hallazgos: Examen técnicamente adecuado, con buena opacificación de la arteria pulmonar y sus ramas. Defecto de llenado parcial asociado a dilatación del vaso en las ramas arteriales para el segmento posterior del LSD; segmento medial del LM; segmentos basal lateral, basal posterior y basal medial del LID y segmento lingular del LSI compatibles con trombos agudos. Tronco de la arteria pulmonar de 29 mm de diámetro. Relación VD/VI < 1. Ambos valores en rango normal. Grandes vasos mediastínicos sin alteraciones. Calcificaciones parietales en el arco aórtico, troncos supraaórticos, válvula aórtica y arterias coronarias. No se observan linfonodos mediastínicos aumentados de tamaño. Corazón aumentado de tamaño, en particular ambas aurículas. Superficies pleurales y pericardio sin alteraciones. Árbol traqueo-bronquial principal permeable. Pulmones hipoinsuflados, sin imágenes de condensación ni nódulos mayores a 5 mm. Esqueleto torácico sin lesiones. Lesión hipodensa subdiagragmática derecha, con calcificaciones periféricas, de naturaleza indeterminada. Lesiones de aspecto quísticas renales izquierdas.
Impresión diagnóstica: Tromboembolismo pulmonar segmentario bilateral, sin signos de sobrecarga ventricular derecha. Corazón aumentado de tamaño, en particular ambas aurículas.